TC de tórax

Descripción de hallazgos:
Vía aérea principal permeable. Extensos focos de relleno alveolar multifocales bilateral, mayores en los lóbulos superiores, que han aumentado en extensión respecto a examen previo, especialmente a izquierda. Derrame pleural bilateral leve a moderado, mayor a derecha, de similar cuantía. No se observa neumotórax. Grandes vasos del mediastino permeables. El tronco arteril pulmonar mide 31 mm. Corazón de tamaño conservado. No se observa derrame pericárdico. Reservorio subcutáneo pectoral derecho con catéter con extremo distal en aurícula derecha. Catéter central subclavio izquierdo con extremo distal en vena cava superior. Sonda enteral avanzada a abdomen. Esqueleto torácico sin lesiones infiltrativas.

Impresión:
Hallazgos compatibles con neumonía multifocal, de mayor extensión que en examen previo. Derrame pleural bilateral sin cambios.